ANTECEDENTES:
Sepsis severa. Se compara con tomografía del mayo de 2018.

DESCRIPCIÓN DE HALLAZGOS:
Vía aérea principal permeable. Secreciones traqueales. Enfermedad pulmonar difusa con fibrosis avanzada, con extensa panalización, que sólo respeta parte de los lóbulos superiores, sin cambios significativos, a la que se ha agregado vidrio esmerilado difuso en el lóbulo superior derecho y otro focos parcheados en el lóbulo medio y peribroncovasculares en el lóbulo superior izquierdo. No se observa focos de condensación ni derrame pleural, tampoco nódulos de aspecto sospechoso. El tronco de la arteria pulmonar mide 30 mm. Calcificaciones parietales aórticas, en troncos supraaórticos y arterias coronarias. Corazón de tamaño conservado. No se observa derrame pericárdico. Linfonodos mediastínicos paratraqueales superiores derechos e inferiores bilaterales, subaórticos y paraaórticos aumentados de tamaño hasta 17 mm en la región paratraqueal derecha. No se observa lesiones óseas destructivas. Engrosamiento de la glándula suprarrenal izquierda. Nódulo hipodenso de aspecto quístico exofítico renal izquierdo de 50 mm.

IMPRESIÓN DIAGNÓSTICA:
Enfermedad pulmonar difusa con extensa fibrosis, con aparición de focos de vidrio esmerilado bilaterales de predominio en lóbulo superior derecho, que pueden corresponder a proceso inflamatorio infeccioso o a exacerbación. Adenopatías mediastínicas. Ateromatosis aortocoronaria.